Hallazgos:
Han aparecido numerosos nódulos pulmonares en el lóbulo inferior derecho y los preexistentes han aumentado de tamaño. El nódulo del segmento basal lateral del LID que media 2 cm actualmente mide 4,8 cm. El nódulo del segmento basal posterior del LID que medía 1,2 cm actualmente mide 4,5 cm. Todos los restantes nódulos preexistentes han aumentado de tamaño. En el lóbulo inferior izquierdo han aparecido varios nódulos pulmonares, el mayor de aproximadamente 3 cm. En el lóbulo superior izquierdo ha aparecido un nódulo de 0,9 cm. Conglomerado de adenopatías subcarinales que alcanzan un diámetro de 6 cm en el eje transversal. Adenopatía paratraqueal inferior derecha de 3,4 cm de diámetro. Adenopatías paratraqueales superiores derechas de 1,3 cm. Nódulos en las glándulas SSRR. Conglomerado de adenopatías retroperitoneales.